TC de tórax
Hallazgos: Árbol traqueo-bronquial principal permeable. Enfermedad pulmonar difusa caracterizada por el extenso retículo con bronquiolectasias por tracción, áreas de panalización de predominio periféricol, asociado a escasas áreas de vidrio esmerilado peribroncovascular y bibasal. En la regiones superiores se visualicen imágenes quísticas que no se confunden con enfisema. A la panalización de los signos de fibrosis son evidentes en el tercio medio e inferior. No se identifica focos de condensación. Opacidad nodular peribronquial en el lóbulo inferior derecho, de 15 mm que se asocia a dilatación de la vía aérea. Superficies pleurales y pericardio sin alteraciones. Corazón de tamaño normal. Calcificaciones coronarias y en la válvula aórtica. Reservorio de quimioterapia la región pectoral izquierda con extremo distal del catéter en vena innominada, la que se aprecia colapsada. Ateromatosis aórtica. Resto de los grandes vasos mediastínicos de trayecto y calibre normales. Múltiples linfonodos cervicales y mediastínicos prominentes, todos menores de 10 mm. Pequeña lesión hipodensa de bordes escleróticos en el 11º arco costal posterior derecho, de 3 mm. Nódulos tiroideos bilaterales de hasta 6 mm a izquierda. Cambios postquirúrgicos de gastrectomía con ascenso del muñón gástrico y enteral.
Impresión: Enfermedad pulmonar difusa fibrosante con patrón UIP. Nódulo peribronquial en el LII. Se sugiere control. Secuelas de trombosis venosa en el tronco braquiocefálico izquierdo. Ateromatosis aortocoronaria. Nódulos tiroideos.